Informe de TC de tórax
Hallazgos: Aorta torácica de calibre normal en todos sus segmentos, con diámetro máximo de 28 mm en aorta ascendente. No se identifican flaps de disección, imágenes sugerentes de hematomas ni engrosamiento parietal significativo. Troncos supraaórticos permeables, de configuración habitual, sin engrosamientos parietales evidentes. Como variante anatómica se aprecia origen de la arteria vertebral izquierda desde el arco aórtico, la cual impresiona hipoplásica. Corazón de tamaño conservado. Mínimo cantidad de líquido pericárdico, con grosor de hasta 3 mm. No se observa derrame pleural No se observan linfonodos mediastínicos mayores de 10 mm. Árbol traqueo-bronquial principal permeable. Discreto engrosamiento bronquial, con escasas imágenes de impactación mucosa de la vía aérea distal. Bandas atelectásicas bibasales, algo mayores en base izquierda donde se asocia a bronquiolectasias. Parénquima pulmonar sin imágenes de condensación ni nódulos mayores de 5 mm. esqueleto torácico sin lesiones de aspecto infiltrativas evidentes. Cambios degenerativos de la columna vertebral, con calcificación del ligamento longitudinal anterior.
Impresión: Estudio de aorta torácica, sin hallazgos patológicos significativos. Mínimo derrame pericárdico.